INFORME DE TC DE TÓRAX
HALLAZGOS: Tráquea y bronquios permeables. Acumulo de secreciones en la pared posterior de traquea proximal. No se observan focos de condensación. Se observan escasos quistes pulmonares bilaterales con contenido aereo no mayores de 13 mm de diámetro, que posiblemente corresponden a cambios propios de la edad. No se observan linfonodos mediastínicos aumentados de tamaño. Arteria pulmonar de calibre nornal Aorta de calibre conservado, presenta calcificaciones parietales en arco aórtico y aorta descendente, con algunas calcificaciones en las coronarias.
IMPRESIÓN: Ateromatosis calcificada de aorta torácica y arterias coronarias. Pequeños quistes pulmonares bilaterales, }